Informe de TC de tórax
Hallazgos: Árbol tráqueo-bronquial principal permeable. Grandes vasos mediastínicos de trayecto y calibre normal. Pulmones bien insuflados, sin imágenes de condensación ni nódulos. No se observa derrame pleural. No se observa linfonodos mediastínicos aumentados de tamaño. Corazón de tamaño normal. Fractura de clavícula izquierda antigua. Discreta irregularidad de la superficie de la plataforma superior de T5 con leve acuñamiento.
Impresión: Los hallazgos de T5 pueden corresponder a una lesión traumática reciente.